Informe de TC de tórax

Hallazgos:
Examen limitado por adquisición en espiración. Vía aérea principal permeable. Derrame pleural bilateral leve. Atelectasia parcial de los lóbulos inferiores. No se observa nódulos sospechosos. Derrame pericardico leve - moderado. Corazón aumentado de tamaño, con crecimiento de las cámaras derechas. Calcificaciones en arterias coronarias. Dilatación y contenido hipodenso en el lumen de la arteria coronaria derecha, que compromete sus tres tercios. Grandes vasos mediastínicos de trayecto normal. Aorta descendente levemente aumentada de calibre, de 33 mm, y con placas ateromatosas hipodensas, de superficie algo irregular. No se observan linfonodos mediastínicos aumentados de tamaño. No se observan lesiones destructivas en el esqueleto torácico. Cambios degenerativos en columna de segmentos torácicos. Dos catéteres centrales izquierdos con extremo en vena cava superior. Pequeño nódulo hipodenso tiroideo derecho de 5 mm.

Impresión:
Signos de trombosis de aspecto agudo de arteria coronaria derecha. Derrame pleural bilateral leve y derrame pericárdico. Cardiomegalia. Ateromatosis aórtica.